Tomografía computada de tórax
Hallazgos: Árbol tráqueo-bronquial principal permeable. Disminución de volumen de ambos pulmones. Se observan áreas de opacidades reticulares y en vidrio esmerilado difuso asociado bronquiectasias por tracción en ambos campos pulmonares, de predominio basal y periférico, las que han permanecido estables en comparación a examen previo. Ya no se observa derrame pleural derecho. Grandes vasos mediastínicos de trayecto y calibre normal. Corazón de tamaño normal. No se observa linfonodos mediastínicos aumentados de tamaño. Dilatación esofágica hasta un diámetro aproximado de 3.7 cm Placas cálcicas parietales en aorta y en el origen de las arterias coronarias.. Nodulo hepatico hipodenso de 8 mm de diámetro.
Impresión: Enfermedad pulmonar intersticial con elementos de fibrosis, estable. Dilatación esofágica.